Informe de TC de tórax
Hallazgos: Árbol traqueo-bronquial principal permeable. Secreciones en el bronquio fuente derecho y en la carina. Pulmones sin imágenes de condensación ni nódulos sospechosos. Superficies pleurales y pericardio sin alteraciones. Corazón de tamaño normal. Grandes vasos mediastínicos de trayecto y calibre normales. Defecto de llene endoluminal compatible con trombo en una rama subsegmentaria basal posterior derecha, en el segmento anterior del LSD y en el basal lateral del LII. No se observan linfonodos mediastínicos aumentados de tamaño. Esqueleto torácico sin lesiones traumáticas ni infiltrativas evidentes. En el pedículo derecho del cuerpo vertebral T9, se identifica una lesión ósea de aspecto no agresivo, con matriz trabeculada, sugerente de hemangioma. Cambios degenerativos de la columna, destacando un nódulo de Schmorl prominente en la plataforma superior de T2. Dilatación esofágica con abundante contenido liquido en su interior.
Impresión: Examen sin evidencia de diseminación intratorácica de su patología de base. Signos de tromboembolismo pulmonar subsegmentario bilateral de aspecto reciente, sin sobrecarga de las cavidades derechas. Dilatación esofágica con abundante contenido en su interior NOTA: Se informan los hallazgos al paciente, y se indica que debe acudir al servicio de urgencias y comunicarse con su médico tratante a la brevedad.